Tomografía computada de tórax

Hallazgos:
Vía aérea principal permeable. No se observa focos de condensación. Persiste nódulo de 2 mm en el segmento basal ántero-medial del lóbulo inferior izquierdo sin cambios. No se observa derrame pleural. Aorta torácica permeable y de calibre normal. El tronco de la arteria pulmonar mide 31 mm. Corazón de tamaño conservado. No se observa linfonodos mediastínicos aumentados de tamaño.

Impresión:
Pequeño nódulo pulmonar izquierdo de naturaleza indeterminada, estable en tamaño. Leve aumento de calibre del tronco de la arteria pulmonar.